TC DE TÓRAX
DESCRIPCIÓN DE HALLAZGOS: Arbol traqueo bronquial principal permeable. Las estructuras vasculares mediastínicas no presentan alteraciones. No se observan linfonodos ni mediastino aumentado de tamaño. Cámara cardíaca de tamaño normal. Pequeño nódulo calcificado de aspecto residual en el segmento anterior del lóbulo superior derecho sin cambios. No se identifica otros nódulos pulmonares. No se observa derrame pleural.
IMPRESIÓN: Pequeño nodulo pulmonar calcificado de aspecto benigno